Informe de TC de tórax

Descripción de hallazgos:
Árbol tráqueo-bronquial principal permeable. Se ha resuelto el pequeño foco de vidrio esmerilado en el segmento medial del lóbulo inferior derecho. Persiste mínimo retículo intralobulillar bibasal y de lóbulo medio. Ha disminuido el engrosamiento septal subpleural del lóbulo inferior derecho y medio. No se observa panalización. Pequeño nódulo pulmonar subpleural de 3 mm en el segmento superior del lóbulo inferior derecho (imagen 174), sin cambios. No han aparecido otros nódulos pulmonares. Pleura sin alteraciones. Corazón de tamaño normal. Pericardio sin alteraciones. Grandes vasos mediastínicos de trayecto y calibre normal. Calcificaciones en arco aórtico y aorta descendente. No se observa linfonodos mediastínicos aumentados de tamaño. Reservorio en región pectoral derecha con catéter con extremo distal en vena cava superior. Esqueleto torácico sin lesiones destructivas. Pequeña hernia hiatal por deslizamiento. Pequeños nódulos hipodensos tiroideos bilaterales.

Impresión diagnóstica:
Pequeño nódulo pulmonar del lóbulo inferior derecho, sin cambios. Mínimo retículo pulmonar derecho, compatible con enfermedad intersticial inicial, sin cambios. Ateromatosis aórtica. Pequeña hernia hiatal. Pequeños nódulos tiroideos.